Tomografía computada de tórax
Descripción de hallazgos: Tráquea y bronquios fuentes permeables, de calibre normal. El parénquima pulmonar presenta una alteración difusa caracterizada por patrón reticular de distribución periférica subpleural y bilateral, asociado a bronquiectasias por tracción, algunos quistes subpleurales y escaso panal de abejas de predominio posterior y basal. No se observa condensación, nódulos ni derrame pleural. Adenopatía paratraqueal izquierda de 10 mm. Corazón de tamaño normal. Sin derrame pericárdico. Ateromatosis calcificada de vasos coronarios. Aorta de calibre y trayecto normal. Ateromatosis calcificada de la aorta y vasos supraaórticos. Tronco de la arteria pulmonar de calibre normal, mide 25 mm. Esqueleto torácico sin lesiones destructivas. Espondilosis dorsal. Nódulo suprarrenal izquierdo, mide 29 x 20 mm. Con características de adenoma. Nódulo hipodenso en el lóbulo tiroideo izquierdo de 11 mm en su diámetro mayor.
Impresión: Enfermedad pulmonar difusa fibrosa, compatible con patrón UIP. Nódulo suprarrenal izquierdo. Nódulo tiroideo del lóbulo izquierdo.